TOMOGRAFÍA COMPUTADA DE TÓRAX
HALLAZGOS: Traquea y bronquios permeables, de calibre normal. No se observan focos de condensación ni nódulos mayores de 3 mm. Superficies pleurales normales, sin derrame. Aorta torácica y arteria pulmonar de calibre conservado. Aterosclerosis aórtica. Corazón de tamaño normal. No se observan adenopatías hiliares o mediastínicas. Nódulo tiroideo. No se identifican lesiones óseas.
IMPRESIÓN DIAGNÓSTICA: Examen sin hallazgos sugerentes diseminación en el tórax.